Hallazgos:
Árbol traqueo-bronquial principal permeable. Enfermedad pulmonar difusa caracterizada por retículo periférico asociado a escaso vidrio esmerilado y bronquielectasias por tracción con gradiente ápico-basal. Área de panalización en la región basal del lóbulo medio. Pulmones sin imágenes de condensación ni nódulos sospechosos. Algunas imágenes quísticas pulmonares de hasta 11 mm en el segmento apicoposterior de lóbulo superior izquierdo, inespecíficas. Corazón de tamaño normal. Pericardio algo engrosado, sin derrame. Ateromatosis calcificada aortica y coronaria. Grandes vasos mediastínicos de calibre normal, aorta elongada. El tronco de la arteria pulmonar mide 21 mm. Linfonodos paratraqueales inferiores derechos de hasta 10 mm. Esqueleto torácico sin lesiones infiltrativas evidentes. Secuelas de fracturas en clavícula derecha y arcos costales anteriores y posteriores derechos. Algunos divertículos en los segmentos visibles del colon.

Impresión:
Examen sin evidencia de diseminación torácica. Enfermedad pulmonar intersticial difusa, con elementos de fibrosis, posiblemente en contexto de AR. Ateromatosis aortica y coronaria.